Tomografía computada de tórax
Hallazgos: Árbol traqueo-bronquial principal permeable. Focos de condensación en los segmentos basales de ambos lóbulos inferiores. Focos de condensación peribroncovascular en el segmento anterior del lóbulo superior derecho y en el segmento medial del lóbulo medio. Opacidades en vidrio en esmerilado con nodulillos también en vidrio esmerilado de distribución en árbol en brote en los segmentos anterior del lóbulo superior derecho, medial del lóbulo medio y en todos los segmentos del lóbulo inferior izquierdo. Superficies pleurales y pericardio sin alteraciones. Corazón de tamaño normal. Grandes vasos mediastínicos de trayecto y calibre normales. Ateromatosis del arco aórtico. No se observan linfonodos mediastínicos aumentados de tamaño. Esqueleto torácico sin lesiones.
Impresión: Focos de condensación bilaterales, de predomino mínimo en ambos lóbulos inferiores, en el segmento anterior del lóbulo superior derecho y segmento medial del lóbulo medio, asociado a imágenes en vidrio esmerilado y nodulillos en vidrio esmerilado con distribución en árbol en brote, sugerente proceso inflamatorio infeccioso.